Tomografía computada de tórax

Hallazgos:
Vía aérea principal permeable. Trazas de enfisema centroacinar. No se observa imágenes de condensación ni nódulos sospechosos. Ha aparecido una opacidad en vidrio esmerilado periférica que compromete el segmento superior del lóbulo inferior derecho, mide aproximadamente 42 mm. Superficies pleurales y pericardio sin alteraciones. Corazón de tamaño normal. Calcificación de vasos coronarios. Grandes vasos mediastínicos de calibre normal, permeables. Ateromatosis aórtica. No se observa linfonodos mediastínicos aumentados de tamaño. Persistencia de las lesiones óseas líticas en cuerpos vertebrales dorsales y elementos posteriores, esternales y costales, sin cambios significativos. Fractura antigua del séptimo arco costal derecho.

Impresión diagnóstica:
Aparición de foco de vidrio esmerilado en el lóbulo inferior derecho, de naturaleza indeterminada, pudiera ser de origen inflamatorio, indispensable controlar. Resto del estudio sin variaciones.